Informe de TC de tórax
Hallazgos: Imágenes de enfisema paraseptal y centrolobulillar distribuidos fundamentalmente en los lóbulos superiores, el que se mezcla progresivamente con imágenes de panal, hacia las bases pulmonares. En ambos lóbulos superiores, lóbulo medio y en el segmento superior del lóbulo inferior derecho se observa algunas áreas de aumento de atenuación en “vidrio esmerilado”. Cámaras cardíacas derechas discretamente aumentadas de tamaño. El tronco de la arteria pulmonar se observa de calibre dentro de rangos normales. Aorta con abundantes placas calcificadas en su pared. Linfonodos mediastínicos aumentados de tamaño. Árbol traqueo bronquial principal permeable.
Impresión: Hallazgos compatibles con enfermedad pulmonar difusa, con patron compatible con UIP asociada a enfisema. Las zonas de atenuación en vidrio esmerilado pueden corresponder a un cuadro infeccioso sobreagregado o un fenómeno de exacerbación de su enfermedad intersticial difusa.